TC de tórax

Descripción de hallazgos:
Árbol traqueo-bronquial principal permeable. Signos de lobectomía superior izquierda, con tortuosidad de los bronquios para el lóbulo inferior y clips quirúrgicos en el hilio izquierdo. Han aparecido nódulos sólidos en ambos campos pulmonares, el mayor de ellos de 10 mm en el segmento posterior del LID. Nódulo en vidrio esmerilado de 6 mm en el segmento apical del LSD, sin cambios. Bandas atelectásicas de aspecto cicatricial basales izquierdas. Engrosamiento pleural nodular izquierdo, sin cambios significativos. Pericardio sin alteraciones. Corazón de tamaño normal. Grandes vasos mediastínicos de calibre normal. Doble arco aórtico. No se observan linfonodos mediastínicos aumentados de tamaño. Nódulo hipodenso en el istmo tiroideo de 10 mm. Lesión osteolítica que compromete el quinto arco costal posterior izquierdo y los elementos posteriores del cuerpo vertebral T5, con masa de partes blandas que invade el canal espinal a este nivel, comprimiendo la médula.

Impresión:
Nódulos pulmonares bilaterales sugerentes de metástasis. Lesión osteolítica de aspecto agresivo en el quinto arco costal posterior izquierdo y elementos posteriores de T5, con componente de partes blandas que invade el canal espinal a este nivel, comprimiendo la médula. Focos de engrosamiento pleural izquierdo, sin cambios. Nódulo en el istmo tiroideo.